TC de tórax
Descripción de hallazgos: Árbol tráqueo bronquial principal permeable. Pulmones adecuadamente insuflados, sin imágenes de condensación ni nódulos pulmonares. Superficies pleurales y pericardio sin alteraciones. Corazón de tamaño normal. Grandes vasos mediastínicos de trayecto y calibre normal. El tronco de la arteria pulmonar mide 24 mm, la aorta ascendente mide 23 mm y la aorta descendente 21 mm en sus diámetros mayores. No se observa linfonodos mediastínicos aumentados de tamaño. Esqueleto óseo sin alteraciones.
Impresión: Examen sin hallazgos de significado patológico.